Informe de TC de tórax
Hallazgos: El examen muestra una extensa ocupación del hemitórax izquierda por una masa de aspecto neoplásico que compromete el lóbulo superior e inferior, con atelectasia completa del primero. Su límite superior está parcialmente definido dado que se confunde con la atelectasia de este lóbulo. Mide aprox. 8,1 x 5,2 cm en el plano axial. Contacta la superficie pleural, sin signos categóricos de invasión. Determina oclusión del bronquio para el LSI-lingular y estenosis para bronquio inferior izquierdo. Ramas izquierdas de arteria y vena pulmonar obliteradas en la región hiliar por la masa descrita. Engrosamiento de septos interlobulillares de aspecto nodular, áreas de vidrio esmerilado y de relleno alveolar en el LII. El pulmón derecho no presenta focos de condensación ni nódulos sospechosos. Adenopatías hiliares izquierdas y supraclavicular ipsilateral, de hasta 18 mm. Linfonodos prevasculares y axiliares izquierdos. Adenopatía de pared torácica izquierda. Líquido pleural izquierdo laminar. Aorta torácica de calibre normal. Corazón de tamaño normal. Cambios degenerativos de columna dorsal con prominentes osteofitos, sin lesiones óseas de aspecto agresivo. Esófago dilatado con contenido líquido.
Impresión: Masa de aspecto neoplásico izquierda que determina oclusión de bronquio lobar superior izquierdo y vasos hiliares. Engrosamiento septal basal izquierdo que puede ser secundario a bloqueo linfático hiliar o linfangitis carcinomatosa. Adenopatías hiliares y supraclavicular izquierda. Atelectasia completa del LSI.